TC DE TÓRAX

DESCRIPCIÓN DE HALLAZGOS:
Traquea y bronquios principales permeables Aorta y vasos supraaorticos de calibre conservado y permeables. Tronco de arteria pulmonar y ramas principales permeables Cavidades cardiacas de tamaño normal. No se observa derrame pericardico. Foco de opacidad en vidrio esmerilado en el segmento apico posterior del lobulo superior izquierdo. Pequeño nodulo de 5 mm en el segmento apical del lobulo inferior izquierdo No se observa derrame pleural ni neumotorax

IMPRESIÓN:
Foco en vidrio esmerilado en lobulo superior izquierdo, inespecifico, pudiera corresponder a un pequeño foco de hemorragia alveolar. Pequeño nodulo pulmonar izquierdo de naturaleza indeterminada